Informe de TC de tórax
Hallazgos: Árbol tráqueo-bronquial principal permeable. Grandes vasos mediastínicos de trayecto y calibre normal. Pulmones bien insuflados, sin sombras de condensación. Nódulo calcificado de 3 mm en el segmento posterior del lobulo superior derecho, sin cambios respecto a examen previo. Nódulo paracisural de 3 mm en el segmento lingular, presente en examen previo. No se observa derrame pleural. Nódulo de 2 mm calcificado en el segmento superior del lobulo inferior derecho, sin cambios respecto a examen previo. No se observa linfonodos mediastínicos aumentados de tamaño. Corazón de tamaño normal.
Impresión diagnóstica: Nódulos pulmonares calcificados de aspecto benigno, sin cambios respecto a examen previo. Nódulo paracisural de aspecto indeterminado, sin cambios respecto a examen previo.